TC DE TÓRAX

HALLAZGOS:
Árbol traqueo-bronquial principal permeable. Bandas atelectásicas subsegmentarias basales. No se observan imágenes de condensación. Nódulo sólido subpleural de 5 mm en el segmento lateral del lóbulo medio (imagen 200). Nódulo de 3 mm en el lóbulo superior derecho, adyacente a la pleura mediastínica (imagen 106). Leve derrame pleural izquierdo y leve derrame pericárdico. Corazón de tamaño normal. Aorta elongada y tortuosa, con escasas ateromatosis marginales. La arteria pulmonar de calibre conservado. No se observan adenopatías hiliares o mediastínicas. Linfonodos cervicales inferiores y axilares normales. Hígado de contornos lobulados y tamaño disminuido. Presenta una masa sólida lobulada, que mide hasta 8 cm en relación al domo hepático. Importante ascitis. Esqueleto torácico visible, sin lesiones traumáticas ni infiltrativas evidentes. Menor desarrollo de la musculatura pectoral derecha.

IMPRESIÓN DIAGNÓSTICA:
Masa abdominal en relación al domo hepático. Ascitis. Pequeños nódulos pulmonares inespecíficos. Leve derrame pleural izquierdo y pericárdico.